TC de tórax

Hallazgos:
Artefacto metálico que limita la evaluación del examen. Árbol traqueo-bronquial principal permeable, con secreciones traqueales. Pulmones hipoinsuflados. Focos de condensacion parchados en ambos pulmones, de predominio peribroncovascular. Opacidades en vidrio esmerilado difusas bilaterales. Engrosamiento de septos interlobulillares de predominio basal derecho. Derrame pleural bilateral de moderada cuantía, con atelectasia pasiva de lóbulos inferiores. No se observa nódulos pulmonares sospechosos. Corazón de tamaño en límite normal alto. Calcificaciones coronarias. Aorta y arteria pulmonar de diámetro normal. Calcificaciones parietales en aorta y vasos supra-aorticos. Cisura para el lóbulo de la ácigos, como variante constitucional. Linfonodos mediastínicos prominentes paratraqueales superiores e inferiores, subaorticos y subcarinales, de hasta 12 mm. Esqueleto torácico sin lesiones traumáticas ni infiltrativas evidentes. Fusión del primer y segundo arco costal anterior izquierdos, como variante anatómica. Dispositivo de marcapasos en región pectoral izquierda, con electrodos en auricula y ventrículo derechos.

Impresión:
Focos de condensación parchados bilaterales, inespecíficos.Enggrosamiento septal, y derrame pleural.Podría estar en contexto de edema pulmonar. Opacidades en vidrio esmerilado difusas bilaterales, podrían ser de origen inflamatorio-infeccioso, otra posibilidad son cambios hipoventilatorios. Adenopatías mediastínicas. Ateromatosis aortocoronaria y de vasos supra-aorticos.